Tomografía computada de tórax

Antecedentes clínicos:
Metástasis hepática de cáncer de colon resecada más quimioterapia. Control, se compara con último examen del junio de 2018.

Descripción de hallazgos:
Vía aérea principal permeable, con secreciones en el lumen de la tráquea. No se observa focos de condensación. Muy pequeñas imágenes centrolobulillares en el segmento apical del lóbulo superior derecho y en el segmento apicoposterior del lóbulo superior izquierdo, inespecíficas, posiblemente inflamatorias. Mínimo enfisema pulmonar centroacinar. Nódulos pulmonares sólidos de 8 mm en el segmento basal anterior, de 4 mm en el segmento basal lateral del lóbulo inferior derecho (imagen 273) y de 4 mm en el segmento basal anteromedial del lóbulo inferior izquierdo (imagen 203), todos sin variaciones significativas. No han aparecido otros nódulos. Nódulos calcificados pulmonares derechos, benignos. Pequeñas opacidades alveolares subpleurales en la base izquierda, que han permanecido estables. Ascenso del hemidiafragma izquierdo. No se identifica derrame pleural. Grandes vasos mediastínicos permeables y de calibre normal, con algunas placas de ateroma parietales aórticas parcialmente calcificadas, varias de superficie irregular en el arco. Reservorio de quimioterapia en región pectoral derecha, con extremo distal de catéter insinuado en aurícula derecha. Corazón de tamaño conservado. Calcificaciones en arterias coronarias. No se observa derrame pericárdico. No se observa adenopatías. No se identifica lesiones óseas destructivas. Leve disminución de altura anterior de cuerpos vertebrales dorsales medios, de aspecto degenerativo.

Impresión diagnóstica:
Estabilidad de los pequeños nódulos pulmonares bilaterales. Mínimo enfisema pulmonar. Ateromatosis aortocoronaria.